Hallazgos: Árbol tráqueo-bronquial principal permeable. Nodulo solido pulmonar de 7 mm en el LIS en el segmento basal medial del LID. Pequeños nodulos paracisurales en el segmento posterior del LSD, con aspecto de linfonodos intrapulmonares, menores de 3 mm de diámetro Corazón de tamaño normal. Grandes vasos mediastínicos de trayecto y calibre normal. Ateromatosis aortica con calcificaciones marginales No se observa linfonodos mediastínicos aumentados de tamaño. Tiroides aumentado de volumen a expensas del lóbulo derecho, con varios nódulos heterogéneos, algunos calcificados.
Impresión diagnóstica: Nodulo solido pulmonar en LID de naturaleza indeterminada Bocio multinodular Ateromatosis aortica